Informe de TC de tórax

Descripción de hallazgos:
Reservorio de quimioterapia proyectado a la pared torácica, con el extremo del catéter en vena cava superior. Tráquea y vía aérea principal permeables. No se observan nodulos pulmonares. No hay signos de derrame pleural o neumotórax. Camaras cardiacas de tamaño normal. Grandes vasos mediastinicos sin alteraciones.